Informe de TC de tórax

Hallazgos:
Vía aérea central permeable. No se observan nódulos pulmonares. Se observa atelectasia y condensación del lóbulo inferior izquierdo casi en su totalidad, con vía aérea permeable a este nivel. Moderado derrame pleural izquierdo con algunas burbujas de gas en su interior, con distribución que sugiere loculación, sin significativo realce de la pleura. Drenaje pleural que ingresa por región costal postero-lateral izquierda, con extremo distal a nivel de la base, normosituado,. Corazón de tamaño normal. No se observa derrame pericárdico. Grandes vasos mediastínicos de trayecto y calibre normales. Se observa otro drenaje multipropósito ingresando por vía costal anterolateral izquierda (transdiafragmático), con extremo distal adyacente a prótesis esofágica. Sonda enteral con extremo distal a nivel enteral.

Impresión:
Condensación y atelectasia del lóbulo inferior izquierdo asociada a derrame pleural ipsilateral, posiblemente loculado. Catéteres normosituados.